Informe de TC de tórax
Hallazgos: Árbol tráqueo bronquial principal permeable. Se observa compromiso fibrótico de predominio peribroncovascular, caracterizado por bronquiectasias por tracción bilaterales, cilíndricas, principalmente centrales. Presenta además opacidades reticulares bilaterales asociadas a panal y opacidades en vidrio esmerilado, también con la misma de distribución predominante. También hay algunos de estos elementos en la periferia pulmonar, aunque de significativa menor cuantía y sin gradiente craneocaudal. Patrón de atenuación en mosaico bilateral, compuesto por áreas de baja atenuación que corresponden a atrapamiento aéreo adquisiciones en espiración y por opacidades en vidrio esmerilado parcheadas. No se observa focos de condensación ni nódulos pulmonares sospechosos. Superficies pleurales y pericardio sin alteraciones. Corazón de tamaño normal. Placas calcificadas en arterias coronarias, arco aórtico y aorta descendente. El tronco de la arteria pulmonar mide 31 mm. Resto de grandes vasos mediastínicos de calibre y trayecto normales. No se observa linfonodos mediastínicos aumentados de tamaño, hay algunos linfonodos mediastínicos e hiliares parcialmente calcificados. Esqueleto torácico sin lesiones infiltrativas evidentes. Pequeña hernia hiatal por deslizamiento. Nódulo suprarrenal izquierdo con densidad de tejido adiposo de 24 mm, compatible con mielolipoma.
Impresión: Enfermedad pulmonar difusa fibrosante, inconsistente con UIP, sugerente de neumonitis por hipersensibilidad crónica. Ateromatosis aortocoronaria. Hernia hiatal. Leve dilatación del tronco de la arteria pulmonar.